TC DE TÓRAX

HALLAZGOS:
Aorta torácica de calibre normal, sin imágenes sugerentes de disección, dilataciones aneurismáticas ni placas ateromatosas. Tronco de la arteria pulmonar permeable, de calibre conservado. Árbol tráqueo-bronquial principal permeable. Pulmones bien insuflados, sin sombras de condensación. Pequeño nódulo de 4mm en el segmento anteromedial del lóbulo inferior izquierdo. No se observa derrame pleural. No se observa linfonodos mediastínicos aumentados de tamaño. Corazón de tamaño normal.

IMPRESIÓN:
AngioTC sin evidencias de disección aórtica. Pequeño nódulo pulmonar de naturaleza indeterminada.